TC DE TÓRAX
DESCRIPCIÓN DE HALLAZGOS: Algunos de los nódulos pulmonares visualizados en ambos pulmones han aumentado levemente de tamaño. En especial hay dos nódulos en el segmento apical del lóbulo superior derecho que se han hecho confluentes. Ha aumentado de tamaño una lesión del segmento posterior del lóbulo inferior izquierdo que media 1,8 cm actualmente mide 2 cm y una lesión nodular que se ubica en el lóbulo medio que ha aumentado discretamente, no más de 2 mm. No han aparecido otros nódulos pulmonares ni signos de linfangitis. No hay focos de condensación. Grandes vasos de configuración y calibre conservado. Ateromatosis aórtica. Corazón de tamaño normal. No se observan linfonodos hiliares aumentados de tamaño. Adenopatía mediastínica paraaórtica, sin cambios, mide 2,2 cm.
IMPRESIÓN DIAGNÓSTICA: Leve aumento de tamaño de algunos nódulos pulmonares. Adenopatías mediastínica sin variacion.